Tomografía computada de tórax

Hallazgos:
Árbol tráqueo-bronquial principal permeable. Pulmones bien insuflados, sin imágenes de condensación. Nódulo de 4 mm triangular, adyacente a la cisura en LII, con aspecto de linfonodo intrapulmonar. No se observa derrame pleural. Grandes vasos mediastínicos de trayecto y calibre normal. No se observa linfonodos mediastínicos aumentados de tamaño. El ventrículo izquierdo se observa discretamente dilatado. . Resto de las cavidades cardiacas de tamaño normal. Tiroides aumentada de tamaño en forma difusa.

Impresión diagnóstica:
No se identifican adenopatías. Leve aumento de tamaño del ventrículo izquierdo. Bocio difuso.